TC de tórax

Hallazgos:
La aorta torácica tiene un diámetro aproximado de 31 mm segmento ascendente y 27 mm segmento descendente. La aorta ascendente no presenta calcificaciones. Hay calcificación moderada del arco aórtico y los troncos supraaórticos, y calcificación leve del segmento descendente torácico. Calcificación severa de los tres vasos coronarios. Silueta cardíaca aumentada de tamaño con crecimiento del contorno del VI. No observo adenopatías mediastínicas. No hay contacto directo de la cara posterior del esternón con estructuras cardíacas o vasculares mayores en mediastino. Tráquea y bronquios principales permeables, banda atelectásica en lóbulo superior derecho. Finas atelectasias en segmentos basales de ambos lóbulos interiores.

Impresión:
Ateromatosis cálcica del arco aórtico, no se demuestra calcificaciones en aorta ascendente. Ateromatosis coronaria. Crecimiento del VI.